Hallazgos:
Vía aérea principal permeable. Han disminuido significativamente de densidad las opacidades centrolobulillares en vidrio esmerilado bilaterales antes descritas. Ha aparecido un foco de relleno alveolar periférico alargado en el segmento basal posterior del lóbulo inferior izquierdo. No se observa neumotórax ni derrame pleural. Corazón y vasos del mediastino sin cambios. Catéter central derecho con extremo distal en vena cava superior. No se observan adenopatías, tampoco derrame pericárdico. Resto sin cambios significativos.